Descripción de hallazgos:
Árbol traqueobronquial principal permeable, con engrosamiento bronquial difuso bilateral, similar al estudio previo. Tráquea con morfología "en vaina de sable", y con algunas secreciones. Enfisema paraseptal y centrolobulillar destructivo avanzado bilateral, de similar extensión. No se observan imágenes de condensación ni nódulos sospechosos. Han aparecido tenues opacidades en vidrio esmerilado en el segmento anterior del lóbulo superior derecho, inespecíficas. Nódulos calcificados bilaterales, benignos. Nódulo sólido lingular de 4 mm, sin cambios significativos. Ha aparecido derrame pleural bilateral moderado, mayor a derecha. Corazón de tamaño normal, con dilatación del ventrículo derecho. Calcificaciones coronarias. Ha aparecido leve derrame pericárdico, que alcanza un espesor de 6 mm. Tronco de la arteria pulmonar mide 32 mm. Defecto de llenado en la rama arterial subsegmentaria picoposterior del lóbulo superior izquierdo. Dilatación del istmo aórtico de hasta 43 mm, con una extensión de aproximadamente 60 mm, sin cambios significativos. Ateromatosis aórtica. No se observan linfonodos mediastínicos ni hiliares aumentados de tamaño. Esqueleto tóracico sin lesiones de aspecto agresivo. Espondilosis dorsal. Ha aparecido edema del tejido celular subcutáneo torácico bilateral. Pequeña hernia hiatal por deslizamiento, sin cambios.

Impresión:
Tromboembolia pulmonar en rama para el segmento apicoposterior del lóbulo superior izquierdo. Derrame pleural moderado bilateral mayor a derecha. Dilatación del tronco de la arteria pulmonar y del ventrículo derecho. Enfisema pulmonar extenso, sin cambios significativos. Ateromatosis aortocoronaria. Dilatación del istmo aórtico, sin cambios.